Tomografía computada de tórax
Antecedentes: Paciente con COVID. Observación tromboembolismo pulmonar.
Descripción de hallazgos: Se obtiene adecuada opacificación de la arteria pulmonar y sus ramas principales, no identificando defectos de llene compatibles con trombos. Tronco de la arteria pulmonar de calibre normal, mide 24 mm. Corazón de tamaño normal, con adecuada relación de las cámaras ventriculares, algo desplazado a izquierda contactando el VI y VD con la pared torácica anterolateral izquierda. Válvula aórtica de morfología tricúspide. Aorta torácica ascendente y arco aórtico dilatados, alcanzan hasta 33 mm de diámetro mayor. Raíz y aorta descendente de calibre conservado. Troncos supraaórticos permeables y de origen habitual. Pequeña arteria bronquial que nace desde el arco aórtico, menor de 2 mm. Pericardio fino, sin derrame. No se observa derrame pleural. Algunos linfonodos subcarinales prominentes. Resto de los linfonodos mediastínicos menores de 10 mm. Vía aérea central principal permeable. Imágenes de condensación en todos los lóbulos pulmonares, de predominio periférico y asociados a engrosamiento septal. Hacia los lóbulos inferiores también observan bandas de condensación peribronquiales. No identifico bronquiectasias. Esqueleto torácico sin lesiones agresivas evidentes.
Impresión: Estudio sin evidencia de tromboembolismo pulmonar. Hallazgos altamente sugerentes de covid 19. Dilatación de la aorta ascendente y del arco aórtico.